Descripción de hallazgos: Árbol traqueo bronquial principal permeable. Pulmones sin focos de condensación ni nódulos. No se identifica derrame pleural ni neumotórax. Corazón de tamaño normal, sin derrame pericárdico. Grandes vasos mediastínicos de calibre normal. El tronco de la arteria pulmonar mide 26 mm. No se identifican adenopatías mediatínicas. Presencia de tejido tímico en mediastino anterior, con aspecto de hiperplasia. Hemangioma del cuerpo vertebral de T9.
Impresión diagnóstica: Examen sin hallazgos sugerentes de diseminación torácica.